INFORME DE TC DE TÓRAX

HALLAZGOS:
Árbol traqueo-bronquial principal permeable. No se identifican imágenes de condensación. Nódulo parcialmente calcificado en el segmento anterior del lóbulo superior derecho, sin cambios. Bronquiectasias saculares bilaterales sin cambios, ubicadas principalmente en los segmentos ápico-posterior y anterior del lóbulo superior izquierdo, segmento apical del lóbulo superior derecho y segmento superior del lóbulo inferior derecho, asociada a amplias zonas de atrapamiento aéreo. Engrosamiento de las paredes bronquiales a impactación mucosa en ambos lóbulos inferiores. Persisten fenómenos hipoventilatorios pulmonares bilaterales, caracterizados por áreas parcheadas de vidrio esmerilado. Atelectasias subsegmentarias bibasales y en segmentos posteriores de ambos campos pulmonares. Superficies pleurales y pericardio sin alteraciones. Corazón aumentado de tamaño de forma global, con dilatación severa de ambas aurículas. Grandes vasos mediastínicos de trayecto y calibre normales. Escasa ateromatosis aórtica calcificada. Linfonodos mediastínicos de tamaño normal, algunos de ellos parcialmente calcificados. Esqueleto torácico sin lesiones infiltrativas. Cambios degenerativos de la columna dorsal. Tubo endotraqueal con extremo distal a 42 mm de la carina. Catéter venoso central de inserción periférica derecha con extremo distal en vena cava superior. Sonda enteral con extremo distal infradiafragmático. Catéter de derivación ventrículo-peritoneal transcurriendo por el tejido subcutáneo anterior del hemitórax derecho, con escaso enfisema en su trayecto.

IMPRESIÓN:
Enfermedad difusa crónica de la vía aérea caracterizada por bronquiectasias, engrosamiento de las paredes bronquiales, atrapamiento aéreo y tapones mucosos. Atelectasias subsegmentarias bibasales. Secuela de infección granulomatosa antigua en ambos lóbulos superiores. Cardiomegalia global.